INFORME DE TC DE TÓRAX

HALLAZGOS:
Tráquea y bronquios principales permeables y de calibre normal. En comparación a estudio previo, se observa compromiso intersticial difuso con presencia de retículo de mayor magnitud que en estudio previo, manteniendo el predominio subpleural, asociado a bronquiectasias por tracción y panalización hacia las bases, alternando áreas de parénquima sano. Nódulos calcificados en relación a aspecto posterior del inicio de rama pulmonar izquierda hacia el lóbulo inferior izquierdo de 5.6mm, benigno. Nódulo en la cisura mayor izquierda, poligonal con densidad de 84 UH, de 7mm, sin cambios significativos respecto a estudio previo. No se observa derrame pleural ni neumotórax. Pericardio sin alteraciones Grandes vasos de trayecto y calibre conservado, tronco de la arteria pulmonar mide 24mm de calibre. Calcificaciones parietales aórticas y de arterias coronarias. Corazón de tamaño aumentado. Calcificaciones en el anillo valvular mitral. Adenopatìa subcarinal de 1 3mm de diámetro. Linfonodos hiliares, lobares y segmentarios izquierdos calcificados. Pequeña hernia hiatal por deslizamiento. Pequeña lesión esclerótica en el aspecto inferior del cuerpo vertebral T12 de 5mm de aspecto degenerativo.

IMPRESIÓN:
Enfermedad pulmonar intersticial difusa con criterios consistentes de UIP, con leve progresión de elementos de fibrosis respecto a estudio previo. Ateromatosis aórtica y de arterias coronarias. Calcificaciones en válvula mitral.